Descripción de hallazgos: Árbol traqueo-bronquial principal permeable. Traqueostomía con extremo a 45 mm de la carina, en similar posición y con cuff no insuflado. Secreciones traqueales craneales a la traqueostomía. No han aparecido condensaciones ni nódulos. Se han retirado los tubos pleurales derechos. Líquido laminar residual en relación al trayecto del tubo de drenaje pleural más posterior. No se observa neumotórax. Discreto derrame pleural derecho de similar cuantía y engrosamiento liso de las hojas pleurales. En campo pulmonar izquierdo no se observa derrame significativo. Disminución de la colección en mediastino visceral conocida, ubicada a la altura del arco aórtico. Al medirla en el mismo plano presenta diámetros axiales de 15 x 13 mm, sin burbujas. Se ha retirado el drenaje situado in situ. Linfonodos mediastínicos sin cambios, menores de 10 mm. Resto del examen sin nuevos hallazgos que consignar.
Impresión: Significativa disminución de tamaño de la colección mediastínica. No se han agregado focos de condensación. Leve derrame pleural derecho.